TC de tórax

Descripción de hallazgos:
Árbol traqueo-bronquial principal permeable. Tubo endotraqueal en posición baja, con extremo distal insinuándose al bronquio principal derecho. Escasas secreciones en bronquio fuente derecho e intermediario. Pulmones hipoinsuflados, sin imágenes de condensación ni nódulos sospechosos. Pequeñas bandas atelectásicas bibasales. Superficies pleurales y pericardio sin alteraciones. Corazón de tamaño normal. Grandes vasos mediastínicos de trayecto y calibre normales. Catéter venoso central periférico derecho con extremo distal en aurícula derecha. No se observan linfonodos mediastínicos ni axilares aumentados de tamaño. Esqueleto torácico sin lesiones infiltrativas ni traumáticas. Sonda enteral con extremo distal infradiafragmático.

Impresión diagnóstica:
Examen sin evidencias de neumonía. Tubo endotraqueal insinuado en bronquio principal derecho.